Tomografía computada de tórax

Descripción de hallazgos:
Árbol traqueo-bronquial principal permeable. Leve enfisema centrolobulillar. No se observan imágenes de condensación. Significativo aumento de tamaño del nódulo pulmonar del segmento superior del lóbulo inferior derecho que mide 20 mm (antes 10 mm). Los restantes nódulos conocidos que se controlan y localizan en los lóbulos medio y superior derecho (imágenes 83, 148, y 184) no muestran cambios significativos tamaño. No se observa derrame pleural ni pericárdico. Corazón de tamaño normal. Grandes vasos mediastínicos de trayecto y calibre normales. Ateromatosis aortica . No se observan linfonodos mediastínicos mayores de milímetros. Esqueleto torácico sin lesiones infiltrativas evidentes. Secuelas de fracturas cuarto y quinto arcos costales a derecha. Costilla cervical izquierda. Pequeño focos escleróticos en algunos arcos costales, de carácter inespecífico. Reservorio de quimioterapia en región pectoral derecha, con extremo distal del catéter situado en vena cava superior.

Impresión diagnóstica:
Significativo aumento de tamaño del nódulo pulmonar del segmento superior del lóbulo inferior derecho. Restantes nódulos pulmonares no muestra cambios significativo de tamaño. Seculas de fracturas costales. Focos escleróticos costales de naturaleza indeterminada.